TC de tórax
Hallazgos: Vía aérea principal permeable. Atelectasia basal izquierda. Atelectasia subsegmentaria basal derecha. Quiste de espacio aéreo en segmento medial del lóbulo medio, inespecífico. No se observan nódulos pulmonares mayores de 4 mm. Derrame pleural izquierdo leve y laminar a derecha. Ascenso leve de hemidiafragma izquierdo. Corazón de tamaño normal. Pericardio sin alteraciones. Grandes vasos mediastínicos e hiliares de trayecto y calibre conservado. Placas de ateroma calcificadas en arterias coronarias. Linfonodo paracardíaco derecho de 5 mm. No se observa otros linfonodos mediastínicos aumentados de tamaño. Esofago dilatado con contenido líquido en su lumen y leve hipercaptación de la mucosa. Lesiones degenerativas de columna vertebral. Esqueleto torácico sin evidencias de lesiones infiltrativas.
Impresión diagnóstica: Derrame pleural izquierdo leve y laminar derecho. Ateromatosis coronaria.